Hallazgos:
Árbol traqueo-bronquial principal permeable. Leve dilatación bronquial periférica. Sin imágenes de condensaciones. Nódulo sólido de 7 mm en el segmento apical del LSD (imagen 63, serie 1), sin cambios. Opacidad pulmonar focal mal delimitada retráctil de 11 mm en el segmento apical del LSD (imagen 106, serie 1), estable. Dos nódulos sólidos de 3 mm en segmento superior del LID (imágenes 141 y 150, serie 1) Nódulo subsólido de 4 mm en segmento lingular (imagen 153, serie 1), sin cambios. Lesiones quísticas de pared fina, de 32 mm en el segmento medial del LM y de 9 mm en el segmento basal lateral del LII, sin cambios. Leve enfisema paraseptal. Superficies pleurales y pericárdica sin alteraciones. Corazón de tamaño normal. Grandes vasos mediastínicos de calibre y trayecto normales. No se observa linfonodos mediastínicos aumentados de tamaño. Presencia de escaso tejido tímico en mediastino anterior. Esqueleto torácico sin lesiones infiltrativas evidentes. Espondilosis dorsal multisegmentaria. Hernias diafragmáticas posteriores con contenido adiposo. Dos imágenes quísticas hepáticas. Litiasis renal izquierda de 7 mm no obstructiva.

Impresión:
Opacidad pulmonar focal del lóbulo superior derecho persistente, estable en tamaño. Nódulos pulmonares bilaterales sin cambios. Leve enfisema pulmonar.